TC DE TÓRAX

HALLAZGOS:
Tráquea y bronquios principales permeables. Al comparar con estudio previo del año 2008 se observa progresión del compromiso pulmonar secundario a fibrosis, con aumento del reticulado y las áreas de panalización. A esta alteración se ha agregado un aumento difuso de densidad en vidrio esmerilado del parénquima pulmonar, hallazgo algo más destacado en las regiones superiores. No se observan focos de condensación. Superficies pleurales normales. En el mediastino los grandes vasos presentan calibre y configuración normal. Ateromatosis aórtica. Corazón de tamaño normal. Linfonodos mediastínicos aumentados de tamaño hasta 1.12 cm. Nódulo tiroídeo izquierdo de 10 mm.

IMPRESIÓN:
Enfermedad pulmonar intersticial difusa compatible con UIP. El aumento de densidad en vidrio esmerilado visible en el parénquima puede ser secundario a agudización de su enfermedad intersticial o bien una enfermedad infecciosa oportunista concomitante. Ateromatosis aórtica.